Informe de TC de tórax

Descripción de hallazgos:
Vía aérea traqueo-bronquial principal permeable. Nódulo de 4 mm en el LID (imagen 110) que puede corresponder a impactación mucosa. Nódulo calcificado en el LII. Calcificación y engrosamiento pleural derecha aislada. Superficie pericárdica sin alteraciones. Corazón de tamaño normal. Calcificaciones visibles en arterias coronarias. Grandes vasos mediastínicos de trayecto y calibre normal. El tronco de la arteria pulmonar mide 28 mm. y aorta ascendente mide 38 mm. Calcificaciones en paredes de aorta y sus ramas supraaorticas. No se observan linfonodos de más de 10 mm. de diámetro. Esqueleto torácico sin alteraciones destructivas.

Impresión:
Pequeño nódulo pulmonar derecho de naturaleza indeterminada. Ateromatosis aórtica y coronaria.